TC de tórax

Hallazgos:
Respecto a examen previo persiste sin variación significativa el engrosamiento del esófago distal, con una prótesis normosituada en su interior. Adenopatías mediastínicas peri lesionales. La tráquea y los bronquios principales se ven permeables. Nódulos pulmonares bilaterales, en similar cantidad respecto al estudio previo. Leve aumento de tamaño difuso de la glándula tiroides.

Impresión:
Control de enfermedad neoplásica diseminada.